HALLAZGOS:
Tráquea y bronquios principales permeables. En el parénquima pulmonar los nódulos visibles permanecen de similar tamaño y características, salvo aquél descrito en la región inferior del segmento anterior del lóbulo superior derecho, el cual ha disminuido de tamaño (medía 5 mm y ahora mide 3 mm). Persisten los tractos densos de aspecto cicatricial en ambos vértices pulmonares. A nivel del mediastino se ha hecho evidente un conglomerado de adenopatías en la región subacarinal, que mide 2 x 3.3 cm, que no era evidente en el estudio previo. Aorta y arteria pulmonar de calibre normal. No observo derrame pleural. Corazón de tamaño normal. No observo derrame pericárdico. Adenopatía supradiafragmática derecha de 17 mm, sin variación respecto a examen previo. Reservorio de quimioterapia en pared torácica superior izquierda, con catéter con extremo distal a nivel de la vena cava superior.

IMPRESIÓN:
Control de Ca de ovario. Adenopatías confluentes en la región subcarinal, no evidentes en estudio previo. Nódulos pulmonares, estables, salvo uno de ellos que ha disminuido su tamaño. /addendum 4/28/2010 Addendum escrito por: DR [NOMBRE] Addendum: El examen con el cual se compara corresponde a una TAXC de torax del 13 del 08 del 2009 y no del 2008.